Tomografía computada de tórax

Hallazgos:
Árbol tráqueo-bronquial principal permeable. Grandes vasos mediastínicos de trayecto y calibre normal. Pulmones bien insuflados, sin imágenes de condensación. Nódulo de 4 mm en el lóbulo superior izquierdo. Nódulo calcificado en el lóbulo inferior derecho. No se observa derrame pleural. No se observa linfonodos mediastínicos aumentados de tamaño. Corazón de tamaño normal. Pequeña hernia hiatal por deslizamiento.

Impresión:
Pequeño nódulo pulmonar izquierdo de naturaleza indeterminada. Hernia hiatal.